Tomografía computada de tórax
Hallazgos: Árbol traqueo-bronquial principal permeable, con escasas secreciones en la tráquea superior. Leve engrosamiento difuso de las paredes bronquiales. No se observa focos de condensación ni nódulos pulmonares de carácter sospechoso. El nódulo pulmonar sólido adyacente a cisura menor (imagen 139) no ha presentado cambios desde 2016, mide 4 mm, tiene aspecto de linfonodo intrapulmonar. Mínimo enfisema paraseptal. Superficies pleurales y pericárdica sin alteraciones. Corazón de tamaño normal. Grandes vasos mediastínicos de calibre y trayecto normales. No se observa linfonodos mediastínicos aumentados de tamaño. Esqueleto torácico sin lesiones traumáticas ni infiltrativas evidentes.
Impresión diagnóstica: Examen sin cambios significativos.